TC DE TÓRAX
DESCRIPCIÓN DE HALLAZGOS: Quistes pulmonares de contenido aéreo, bilaterales, sin cambios. No se observa nódulos pulmonares sospechosos. El árbol tráqueo bronquial principal se observa permeable. No se observa linfonodos mediastínicos aumentados de tamaño. Estructuras vasculares mediastínicas sin alteraciones salvo algunas placas cálcicas en las paredes aórticas. No se observa derrame pleural. Cámaras cardíacas de tamaño normal. Calcificaciones en arterias coronarias.
IMPRESIÓN: Sin evidencias de diseminación intratorácica de su enfermedad de base. Enfermedad quística pulmonar sin variaciones.